TOMOGRAFÍA COMPUTADA DE TÓRAX

HALLAZGOS:
Tráquea y bronquios permeables, de calibre conservado. Enfisema pulmonar centro lobulillar y paraseptal visible en los lóbulos superiores. En el segmento posterior del lóbulo superior derecho se observa un nódulo lobulado y espiculado de 22 x 21 mm. En la periferia del segmento posterior se visualiza un pequeño foco de relleno alveolar inespecífico. En el segmento anterior del lóbulo superior derecho se observa una opacidad nodular periférica de 5 mm. No se observa derrame pleural. Grandes vasos de trayecto y calibre conservado. Arteriosclerosis aórtica, de tronco supra aórtico y de arterias coronarias. Corazón de tamaño normal. Prótesis valvular mitral. Pericardio sin alteraciones. Linfonodos hiliares y mediastínicos de tamaño normal. Sutura metálicas esternales. Glándulas suprarrenales normales.

IMPRESIÓN:
Nódulo pulmonar en el segmento posterior del lóbulo superior derecho de aspecto neoplásico. Opacidad nodular periférica de 5 mm en el lóbulo superior derecho. Pequeño foco de condensación periférico en el lóbulo superior derecho. Enfisema pulmonar. Arteriosclerosis aórtica y de arterias coronarias.